Descripción de hallazgos: Ascenso del hemidiafragma izquierdo, con atelectasia parcial de gran parte del lóbulo inferior y desviación del mediastino hacia la derecha Árbol tráqueo-bronquial principal permeable. No se observa focos de condensación. Numerosos nódulos pulmonares sólidos bilaterales de distribución al azar, presentan leve mayor tamaño respecto a estudio previo. El de mayor tamaño se ubica en región central de los segmentos basales del lóbulo inferior derecho, actualmente mide 22 mm (antes medía 19 mm). Cambios fibrocicatriciales en la región apical del lóbulo superior izquierdo, sin cambios. No se observa derrame pleural. Pericardio sin alteraciones. Grandes vasos mediastínicos de trayecto y calibre normales. Calcificaciones parietales de la aorta torácica. Corazón de tamaño normal. No se observa linfonodos mediastínicos aumentados de tamaño. Esqueleto torácico sin lesiones traumáticas ni infiltrativas evidentes.
Impresión diagnóstica: Metástasis pulmonares bilaterales, de leve mayor tamaño que en estudio previo. Ascenso diafragmático izquierdo, con aspecto de una parálisis frénica. Ateromatosis cálcica de aorta torácica.